TC de tórax

Antecedentes:
Control CA de colon operado.

Descripción de hallazgos:
Tráquea y bronquios principales permeables. Estructuras vasculares mediastínicas de trayecto y calibre normales. Placas calcificadas en las paredes aórticas. Corazón de tamaño normal. Tenues opacidades centrolobulillares con atenuación en vidrio esmerilado en ambos lóbulos superiores, posiblemente por bronquiolitis respiratoria asociada a hábito tabáquico. No se observan nódulos pulmonares sospechosos. No se observa derrame pleural. Bronquiectasias aisladas en el lóbulo inferior izquierdo. Leve distensión del esófago.

Impresión:
Sin evidencia de diseminación intratorácica su enfermedad de base. Tenues densidades centrolobulillares en lóbulos superiores, posiblemente en relación a bronquiolitis respiratoria asociada a hábito tabáquico.